TOMOGRAFÍA COMPUTADA DE TÓRAX

HALLAZGOS:
Tráquea y bronquios principales permeables. Estructuras vasculares mediastínicas de trayecto y calibre normales. No se observa linfonodos mediastínicos aumentados de tamaño. Corazón de tamaño normal. Pericardio fino. Electrodos en aurícula derecha y VD.. No se observa foco de condensación. No se observan nódulos pulmonares. Superficie pleural sin alteraciones.

IMPRESIÓN DIAGNÓSTICA:
Examen sin hallazgos patológicos significativos.